Hallazgos: Árbol tráqueo bronquial principal permeable. No se observa focos de condensación. Opacidades pseudonodulares y posiblemente residuales del lóbulo superior derecho sin cambios. Nódulos pulmonares del lóbulo inferior derecho en el segmento basal lateral, de 8 mm (imagen 281) y de 4 mm (imagen 275), sin cambios respecto a estudio previo. No se observa nuevos nódulos. No se observa derrame pleural. Leve engrosamiento pleural apical bilateral. Corazón de tamaño normal. Grandes vasos mediastínicos de calibre y trayecto conservado. Reservorio de quimioterapia en la pared torácica anterior izquierda, con catéter con su extremo distal en vena cava superior. No se observa linfonodos mediastínicos mayores a 10 mm. de diámetro menor. Foco de enostosis en el arco posterior de la quinta costilla izquierda, sin cambios respecto a estudio previo. Pequeña hernia hiatal por deslizamiento.
Impresión diagnóstica: Nódulos pulmonares derechos sin cambios respecto a estudio previo.